Tomografía computada de tórax

Descripción de hallazgos:
Tráquea y bronquios principales permeables, de calibre conservado. Parénquima pulmonar sin focos de condensación ni nódulos sospechosos. Leve derrame pleural izquierdo, de similar cuantía respecto a estudio previo. Numerosos nódulos pleurales izquierdos, con compromiso de la cisura mayor, que impresionan de mayor número y tamaño respecto a estudio previo. Se observa un nódulo en la región basal posterior izquierda de 20 mm, que no es posible precisar si es de origen pleural o corresponde a parénquima atelectásico. Grandes vasos del mediastino de trayecto y calibre conservado. Placas de ateroma en la pared aórtica. Corazón de tamaño normal. No se observa linfonodos mediastínicos aumentados de tamaño. No se observan adenopatías hiliares. Glándula tiroidea aumentada de volumen y de estructura heterogénea. No se identifican adenopatías supraclaviculares y/o axilares. No se observa lesiones óseas infiltrativas. Secuelas de fractura en la porción proximal del húmero derecho. Pequeña hernia hiatal por deslizamiento.

Impresión:
Múltiples nódulos pleurales izquierdos de mayor tamaño y leve derrame pleural izquierdo, sugerentes de enfermedad neoplásica secundaria. Bocio. Hernia hiatal.